TC de tórax

Hallazgos:
Árbol traqueo bronquial principal permeable. Masa de partes blandas lingular inferior adyacente al hilio con un componente endobronquial, de bordes bien definidos, redondeado, con realce heterogéneo, que contacta parcialmente la superficie del pericardio y mide 54 x 55 mm. aproximadamente. No se observan imágenes de condensación. Pequeño nódulo de 3 mm. en el segmento lingular superior. Bandas atelectásicas lingulares y en lóbulo medio. Corazón de tamaño normal. Grandes vasos mediastínicos de calibre y trayecto conservados. Tronco de la arteria pulmonar de 24 mm. No se observan linfonodos aumentados de tamaño en el mediastino. No se observan lesiones óseas traumáticas ni destructivas en el esqueleto torácico. Pequeño foco de enostosis de arcos costales anteriores de tercer y quinta costillas derechas. Múltiples lesiones focales hipodensas en el parénquima hepático que se observa aumentado de tamaño.

Impresión:
Masa pulmonar lingular de aspecto neoplásico, con componente endobronquial, , que dado el contexto clínico es compatible con Tu Carcinoide. Pequeño nódulo de la língula de naturaleza indeterminada. Múltiples lesiones focales hepáticas de aspecto secundario.